Tomografía computada de tórax
Hallazgos: Árbol traqueo-bronquial principal permeable. Foco de atenuación en vidrio esmerilado, parcheados, bilaterales y más evidentes en lóbulo inferior izquierdo, que puede estar en el contexto de contusión pulmonar. Leve derrame pleural izquierdo. No se observa neumotórax. Atelectasias bibasales. Corazón aumentado de tamaño a expensas de cavidades izquierdas. Prótesis valvular mitral. Pericardio sin alteraciones. Prótesis de by-pass aórtico. El resto de los grandes vasos mediastínicos de trayecto y calibre normales. No se observan linfonodos mediastínicos aumentados de tamaño. Alambres de esternotomía alineados y continuos. Fractura del 6to al 9no arcos costales posteriores izquierdos. Pequeña lesión radiolúcida de la glenoides izquierda, de aspecto no agresivo. Pequeña hernia hiatal.
Impresión: Fractura del 6to al 9no arcos costales posteriores izquierdos. Focos de atenuación en vidrio esmerilado que pueden corresponder a focos de contusión pulmonar. Leve derrame pleural izquierdo. By-pass aórtico sin evidencia actual de infiltración. Cardiomegalia de predominio de cavidades izquierdas. Pequeña hernia hiatal. Pequeña lesión radiolúcida de la glenoides izquierda